TC de tórax

Hallazgos:
Árbol traqueo bronquial principal permeable. No se observan imágenes de condensación ni nódulos sospechosos. Superficies pleurales y pericardio sin alteraciones. Corazón de tamaño normal. Importante Ateromatosis coronaria. Grandes vasos mediastínicos de calibre y trayecto normales. Se identifican algunas placas de ateroma calcificadas en el arco aórtico y aorta descendente así como también en el tronco braquiocefálico. No se identifican placas de ateroma en la aorta ascendente. No se observan linfonodos mediastínicos aumentados de tamaño. Esqueleto torácico sin evidencias de lesiones traumáticas ni destructivas. Pequeña hernia hiatal por deslizamiento.

Impresión diagnóstica:
Ateromatosis aórtica y coronaria. Pequeña hernia hiatal por deslizamiento.